TC de tórax

Descripción de hallazgos:
Tráquea y bronquios principales permeables, de calibre normal. No se identifican nódulos pulmonares. Sin condensación, derrame pleural ni neumotórax. Enfisema paraseptal leve. Aumento de tamaño de las adenopatías cervicales inferiores y supraclaviculares izquierdas de hasta 19 mm, presentan realce heterogéneo. No se observa linfonodos mediastínicos mayores de 10 mm. Corazón de tamaño normal. Sin derrame pericárdico. Grandes vasos mediastínicos de trayecto y calibre normal. Esqueleto torácico sin lesiones infiltrativas ni traumáticas evidentes. Reservorio subcutáneo en pared torácica anterior derecha con extremo distal de catéter en vena cava superior.

Impresión diagnóstica:
Adenopatías cervicales inferiores y supraclaviculares izquierdas de mayor tamaño.